INFORME DE TC DE TÓRAX
DESCRIPCIÓN DE HALLAZGOS: Se logra adecuado contraste a nivel de arteria pulmonar y sus ramas segmentarias. Defecto de llenado endoluminal en ramas arteriales del segmento apicoposterior izquierdo compatibles con trombo. Arteria pulmonar de calibre normal, mide hasta 34 mm de diámetro maximo. La relación ventrículo derecho - ventrículo izquierdo es menor a 1 y no se observa desviación del tabique interventricular hacia la izquierda. Aorta toráxica, troncos arteriales supra aorticos y arteria pulmonar de calibre normales y permeables. Corazón de tamaño normal, sin derrame pericardico. Árbol tráqueo-bronquial principal de calibre normal y permeable. Tubo endotraqueal en situación normal. Pulmones bien insuflados, condensación bibasal asociado a derrame pleural bilateralmente escaso. No hay neumotórax. No se observa linfonodos mediastínicos mayores a 10 mm. Sonda enteral visible en esófago.
IMPRESIÓN: TEP segmento apicoposterior izquierdo sin signos de sobrecarga ventricular derecha. Condensación basal pulmonar bilateral. Derrame pleural escaso bilateral. NOTA: Se da aviso inmediato a médico tratante.